TC de tórax

Descripción de hallazgos:
Examen limitado por marcado artefacto por movimiento respiratorio. Vía aérea principal permeable. Tráquea dilatada. No se observa focos de condensación ni nódulos sospechosos. Leve derrame pleural izquierdo. No se observa neumotórax. Grandes vasos mediastínicos permeables. Corazón aumentado de tamaño, con crecimiento de las aurículas. No se observa derrame pericárdico. Calcificaciones coronarias. Linfonodos mediastínicos de tamaño normal. Algunos linfonodos hiliares derechos calcificados. Sonda enteral avanzada a estómago. Catéter yugular derecho con extremo distal en vena cava superior. Fractura conminuta desplazada del tercio proximal de la clavícula izquierda. En relación con un fragmento óseo clavicular izquierdo de 15 mm desplazado hacia el músculo pectoral mayor ipsilateral se observa una colección líquida de aproximadamente 28 mm. Fractura mínimamente desplazada del arco posterior de la primera costilla izquierda. Fracturas cabalgadas del segundo al séptimo arco costales izquierdos. Fracturas con signos de consolidación en evolución del segundo al quinto arcos costales anteriores derechos. Hipercifosis dorsal. Quistes hepáticos en el domo de hasta 40 mm. Sobredistensión vesicular. Quistes renales derechos de hasta 14 mm.

Impresión:
Fractura conminuta desplazada de clavícula izquierda, con pequeña colección líquida en el músculo pectoral mayor izquierdo y fracturas costales bilaterales, según lo descrito. Leve derrame pleural izquierdo. Cardiomegalia. Ateromatosis coronaria.